Hallazgos: Tráquea y bronquios principales permeables. Pulmones adecuadamente insuflados, sin imágenes de condensación. El nódulo en vidrio esmerilado (imagen 95) en la língula mide 6 mm y no presenta cambios al comparar con estudio anterior. Superficies pleurales y pericardio sin alteraciones. Corazón de tamaño normal. Grandes vasos mediastínicos de trayecto y calibre normales. No se observan linfonodos mediastínicos aumentados de tamaño. Esqueleto torácico sin lesiones.
Impresión: Nódulo subsólido estable.